Tomografía computada de tórax
Hallazgos: Examen técnicamente adecuado, con buena opacificación de la arteria pulmonar y sus ramas principales, no se observa defectos de llene en el árbol arterial pulmonar compatibles con trombos. El tronco de la arteria pulmonar mide 27 mm de diámetro. Cámaras cardiacas de tamaño conservado, con relación VD/VI < 1. Leve ateromatosis aórtica parcialmente calcificada. Adenopatía paratraqueal inferior derecha de 11 mm. Persiste leve derrame pericárdico, sin cambios significativos. Superficies pleurales sin alteraciones. Arbol traqueo-bronquial principal permeable. Similar extensión del compromiso pulmonar bilateral, sin embargo en la actualidad corresponde fundamentalmente a focos de condensación, los que predominan en los lóbulos inferiores, con condensación casi completa del lóbulo inferior izquierdo. Algunos de ellos presentan signos del halo reverso. Esqueleto torácico sin lesiones de aspecto agresivo. Cambios degenerativos multisegmentarios de los cuerpos vertebrales y osificación del ligamento longitudinal anterior a nivel dorsal inferior, sin cambios. Esteatosis hepática, colecistolitiasis, hernia hiatal y divertículos de colon no complicados, conocidos, sin variación.
Impresión: Examen sin evidencia de tromboembolismo pulmonar. Neumonía multifocal bilateral, con signos de organización. Leve derrame pericárdico, sin variación significativa. Adenopatías mediastínicas. El resto del estudio sin nuevos hallazgos.